INFORME DE TC DE TÓRAX
DESCRIPCIÓN DE HALLAZGOS: Tráquea y bronquios permeables. Enfisema pulmonar paraseptal leve en la regiones apicales. No se observan focos de condensación o nódulos sospechosos. No se observa derrame pleural. Aorta torácica y arteria pulmonar de calibre conservado. Corazón de tamaño normal. No se observan adenopatías mediastínicas o hiliares. Estructura ósea sin lesiones destructivas. Pequeña imagen hipodensa en cuerpo vertebral dorsal inferior, inespecífica.
IMPRESIÓN DIAGNÓSTICA: Examen sin hallazgos sugerentes de diseminación en el tórax. Leve enfisema pulmonar.